Descripción de hallazgos: Se logra adecuado contraste a nivel de arteria pulmonar y ramas segmentarias. Se observa defecto de llene sugerente de trombo en arteria subsegmentaria que va hacia el segmento basal posterior derecho. Arteria pulmonar a nivel de bifurcación de calibre normal, mide 26. No se observa desviación del septo y la relación de ventrículo derecho / ventrículo izquierdo es menor a 1. Cámaras cardíacas izquierdas con cierta irregularidad miocárdica ventricular. Aorta torácica de calibre normal. Aorta descendente mide 32 mm y la arteria aorto y cava descendente , mide 28 mm. Ateromatosis aórtica. Calcificaciones parietales en pared de arterias coronarias. Stent en descendente anterior. Puentes aorto-coronarios y LIMA permeables. Arbol traqueo bronquial permeable. Bandas atelectásicas basales bilaterales. Algunas imágenes de enfisema centro lobulillar. Derrame pleural bilateral leve, mayor a izquierda. Cambios post quirúrgicos en relación a aspecto anterior del corazón con leve cantidad de líquido y gas remanente en el mediastino. Linfonodos mediastínicos levemente aumentados de tamaño. Suturas en cuerpo esternal continuas. No hay signos de dehiscencia.
Impresión: Compatible con TEP subsegmentario sin signos de sobrecarga ventricular derecha. Derrame pleural bilateral leve, asociado a atelectasias subsegmentarias basales. Ateromatosis aórtica y de arterias coronarias.